Tomografía computada de tórax
Hallazgos: Examen muy limitado por artefacto de movimiento respiratorio. Vía aérea principal permeable. No se observa focos de condensación. Opacidades periféricas bibasales pulmonares de aspecto atelectásico. No se observa nódulos pulmonares sospechosos ni derrame pleural. Grandes vasos mediastínicos de calibre conservado. Corazón de tamaño normal. Catéter central derecho con extremo insinuado en aurícula derecha. Linfonodos mediastínicos de tamaño normal. Linfonodos axilares bilaterales aumentados de tamaño hasta 19 mm. a izquierda en su eje mayor.
Impresión: Fenómenos atelectásicos bibasales. Linfonodos axilares aumentados de tamaño.